Hallazgos:
En el territorio vascular pulmonar se observan defectos de llene, en arterias segmentarias bilaterales de todos los lóbulos, algunos de ellos lineales, que sugieren un proceso de recanalización parcial. El tronco de la arteria pulmonar mide 27 mm. Corazón de tamaño normal. La relación ventrículo derecho- ventrículo izquierdo es menor de 1. Linfonodos hiliares y mediastínicos de tamaño normal. Traquea y bronquios permeables, de calibre conservado. Opacidades lineales de aspecto atelectásico basal izquierdo. Pequeño foco de aumento de atenuación en vidrio esmerilado y condensación periférica en lóbulo inferior derecho, que corresponde a un área de hemorragia- infarto. Aumento de atenuación en vidrio esmerilado y leve reticulado periférico bilateral, que podría corresponder a enfermedad intersticial inicial o sólo fenómenos hipoventilatorios. No se observan nódulos pulmonares sospechosos.

Impresión:
Hallazgos compatibles con tromboembolismo pulmonar sin signos de sobrecarga derecha. Pequeño foco pulmonar periférico que corresponde a un área de hemorragia o infarto.